Tomografía computada de tórax

Hallazgos:
Vía aérea principal permeable. El pequeño foco de condensación del lóbulo superior derecho ha disminuido significativamente de tamaño, persistiendo algunas atelectasias subsegmentarias en el segmento anterior. Fenómenos atelectásicos bibasales. Imágenes quísticas pulmonares bilaterales sin cambios. Ha aparecido engrosamiento septal liso y del intersticio axial bilateral. Derrame pleural laminar bilateral. No se observa neumotórax. Pequeños nódulos tiroideos hipodensos de hasta 7 mm. Aorta de calibre conservado, con placas de ateroma calcificadas parietales y en troncos supraaórticos. Corazón aumentado de tamaño. Extensas calcificaciones en arterias coronarias. Signos de revascularización miocárdica. No se observa el pseudoaneurisma del mediastino anterior previamente descrito. En su lugar, hay leve cantidad de líquido. Linfonodos mediastínicos levemente aumentados de tamaño. Electrodos epicárdicos. Alambres de cerclaje esternal continuos.

Impresión:
Signos de edema intersticial pulmonar. Atelectasias subsegmentarias en lóbulo superior derecho y lóbulos inferiores. Resolución de pseudoaneurisma mediastínico anterior. Resto del examen sin alteraciones significativas.